Hallazgos:
Tráquea y bronquios principales permeables. Enfermedad pulmonar difusa caracterizada por pequeñas zonas de atenuación en vidrio esmerilado, retículo intralobulillar con escasas bronquiolectasias por tracción, con predominio basal y sin predominio claro en el plano axial. No se observa panalización. Estos hallazgos no han variado significativamente respecto a estudio previo. No se observa focos de condensación pulmonar. En los cortes en espiración se objetiva atrapamiento aéreo en los 5 lóbulos. Nódulo pulmonar sólido de 7 mm en el segmento lateral del lóbulo medio (imagen 171) y otro sólido en el segmento basal posterior del lóbulo inferior izquierdo (imagen 250). Ateromatosis aórtica leve. Corazón de tamaño normal. Hipodensidad en el ápex del VI, con aspecto de metaplasia adiposa. No se identifica linfonodos mediastínicos ni hiliares aumentados de tamaño. No se observa lesiones óseas traumáticas ni de aspecto agresivo.

Impresión:
Enfermedad pulmonar difusa fibrosante, con patrón indeterminado. Nódulos pulmonares sólidos, de aspecto inespecífico. Mínima ateromatosis aórtica.